INFORME DE TC DE TÓRAX
DESCRIPCIÓN DE HALLAZGOS: Árbol traqueo-bronquial principal permeable. Diafragma ascendido. Persisten estables respecto a control previo los elementos de fibrosis caracterizados por retículo intralobulillar asociado a bronquiectasias y bronquiolectasias por tracción de distribución peribroncovascular, con predominio en lóbulos inferiores y lóbulo medio. Se observan también tenues opacidades reticulares periféricas con algunas zonas de respeto subpleural. No se observa panalización. Nódulos pulmonares bilaterales, menores de 4 mm, sin cambios significativos respecto a examen previo. No se observa derrame pleural. Corazón de tamaño normal. Grandes vasos mediastínicos de trayecto y calibre normales. Ateromatosis cálcica aórtica y de arterias coronarias. Linfonodos mediastínicos, no mayores a 10 mm en su eje corto, similares a examen previo. Esqueleto torácico sin lesiones. Hemangioma del cuerpo vertebral T5.
IMPRESIÓN: Signos de enfermedad pulmonar difusa con elementos de fibrosis, en el que probablemente coexisten focos de organización y NSIP, sin variación significativa respecto a control previo. Pequeños nódulos pulmonares de naturaleza indeterminada, estables respecto a control previo. Ateromatosis cálcica aórtica y de arterias coronarias. Hemangioma del cuerpo vertebral T5.